Tomografía computada de tórax

Hallazgos:
Pulmones hipoinsuflados. Extensa condensación del lobulo superior e inferior del pulmón derecho. En el segmento basal lateral del lobulo inferior derecho se obseva una condensación con centro hipodenso y nivel hidroaereo de 4 x 3,8 x 2,5 cm, Condensación en el segmento superior y basal posterior del lobulo inferior izquierdo Las condensaciones del pulmon derecho se observan definitivamente de menor tamaño con respecto a tomografia previa. Las del pulmón izquierdo no es posible evaluarlas (no contamos con ventana pulmonar en examen previo para este efecto) Bronquiectasias y efisema paraseptal asociado. Leve derrame pleural bilateral mayor a izquierda. Árbol tráqueo-bronquial principal permeable. Linfonodos mediastínicos aumentados de tamaño a nivel pretraqueal, paratraqueal y subcarinal de hasta 15 mm de diámetro menor. Grandes vasos mediastínicos de trayecto y calibre normal. Corazón de tamaño normal.

Impresión diagnóstica:
Imagen compatible con neumonia multifocal con absceso en el lobulo inferior derecho.